Informe de TC de tórax
Hallazgos: Árbol traqueo-bronquial principal permeable. No se observa imagenes de condensación. Se identifican algunos pequeños nódulos de hasta 3 mm, a modo de ejemplo en los segmentos apical de lóbulo superior derecho (imagen 66), segmento posterior de lóbulo superior derecho (imagen 84), segmento superior del lóbulo inferior derecho (imagen 143), segmento basal posterior derecho (imagen 228 y 257) y língula (imagen 156). Pericardio sin alteraciones. No se observa derrame pleural. Corazón de tamaño normal. Tronco de la arteria pulmonar mide 29 mm. Restantes grandes vasos mediastínicos de trayecto y calibre normales. Placas de ateromas calcificadas en la aorta. Adenopatía subaórtica de 10 mm y epipericárdica de 8 mm. Se observan algunos linfonodos calcificados en hilio derecho. Pequeña hernia de Bochdalek posteromedial derecha. Pequeñas lesiones líticas en el aspecto posterior de los cuerpos de vertebrales de T1 y T2, difíciles de caracterizar por este método estudio debido a su pequeño tamaño. Tornillos metálicos en la cabeza humeral derecha. Tiroides aumentada de tamaño con presencia de calcificaciones a izquierda y nódulos hipodensos bilaterales, el de mayor tamaño de 16 mm a izquierda. En cortes visibles del abdomen se identifican algunas lesiones focales hepáticas hipodensas de hasta 21 mm de diámetro. Defecto de llene en vena cava inferior que impresiona corresponder a la presencia de un trombo y menos posiblemente por artefacto de flujo. Calcificación en espesor del tejido mamario izquierdo.
Impresión: Pequeños nódulos pulmonares bilaterales, de aspecto indeterminado. Adenopatías subaórtica y epipericárdica, indeterminadas. Lesiones líticas en cuerpos vertebrales de T1 y T2, difícil de caracterizar por su pequeño tamaño. Considerar evaluar con RM con contraste. Ateromatosis aórtica. Bocio nodular. Lesiones focales hepáticas hipodensas, no caracterizables en este estudio no dirigido.